TC DE TÓRAX
DESCRIPCIÓN DE HALLAZGOS: Tráquea y bronquios principales permeables. Leve engrosamiento bronquial bilateral. Bandas atelectásicas bibasales. Arteria pulmonar de calibre aumentado, mide 36 mm. No se observan evidentes defectos de llene en el territorio vascular pulmonar. Ateromatosis aórtica con leve dilatación en el cayado donde alcanza un diámetro de 37 mm. Corazón de tamaño normal. Leve cantidad de líquido pericárdico. No se observan linfonodos mediastínicos, hiliares ni parietales aumentados de tamaño. No se observa derrame pleural. Estructura ósea sin hallazgos significativos. Vesícula con cálculos calcificados de hasta 10 cm. Lesiones quísticas renales bilaterales. Glándula tiroides aumentada de volumen y de estructura heterogénea.
IMPRESIÓN DIAGNÓSTICA: Signos inflamatorios bronquiales. Aumento del calibre de arteria pulmonar, sugerente de hipertensión pulmonar. Aterosclerosis aórtica y leve dilatación en el cayado.